TC DE TÓRAX

HALLAZGOS:
Se obtiene contraste adecuado de la arteria pulmonar y sus ramas. El tronco de la arteria pulmonar mide 2.4 cm de diámetro. No identifico defectos de llene sugerente de trombo. Árbol traqueo bronquial principal permeable. Aorta de calibre normal, con múltiples calcificaciones parietales. Insuflación pulmonar adecuada. No observo nódulos pulmonares. Corazón de tamaño normal. Aumento de la cifosis dorsal. A nivel del cuerpo de D10 se observa foco osteoblastico. La suprarrenal izquierda presenta una lesión redondeada, bien definida, de bordes bien definidos de 12 mm de diámetro, de densidad grasa (menos 80 UH), compatible con un mielolipoma. Riñón izquierdo visualizado parcialmente a nivel del tercio superior, en su cara posterior presenta una imagen quística de contenido hipodenso de 5 x 2,4 cm. que no se visualiza completamente.

IMPRESIÓN:
Examen negativo para tromboembolismo pulmonar. Lesión compatible con mielolipoma suprarrenal izquierdo. Lesión quistica perirrenal posterior izquierda, visualizada parcialmente, de estimarse necesario se sugiere estudiar en forma dirigida.